Antecedentes: Neumonía de lenta resolución asociada a masa mamaria. No se cuenta con tomografías previas.
Hallazgos: Vía aérea principal permeable, con algunas secreciones en el lumen de la tráquea. No se observa focos de condensación. Atelectasia completa del lóbulo inferior izquierdo y de parte del lóbulo inferior derecho. Algunas opacidades en vidrio esmerilado peribroncovasculares en el lóbulo superior derecho. Leve derrame pleural bilateral, sin signos de organización. No se identifica nódulos pulmonares de carácter sospechoso. Grandes vasos mediastínicos permeables. Aumento de calibre del tronco de la arteria pulmonar, mide 36 mm. Extensas placas de ateroma hipodensas ulceradas en el arco y aorta descendente. Orígenes de los troncos supraaórticos permeables. Dilatación de la aorta ascendente hasta 49 mm, este segmento presenta una imagen hipodensa con morfología en semiluna, pero de mayor densidad que en las restantes placas parietales, desde de la raíz aórtica, distal a la emergencia de las arterias coronarias, hasta la primera porción del arco, de 9 mm de espesor. Corazón de tamaño conservado. Leve a moderado derrame pericárdico, con densidad mayor que el agua. Algunos linfonodos mediastínicos de hasta 12 mm a nivel paratraqueal inferior derecho. Linfonodos hiliares derechos calcificados. Catéter epicutáneo derecho con extremo distal insinuado en aurícula derecha. Luxación anterior e inferior glenohumeral izquierda, asociada a pequeños fragmentos óseos adyacentes a la glenoides, distensión y líquido sinovial y aumento de volumen de las partes blandas adyacentes. Secuelas de fracturas costales derechas. No se observan lesiones óseas infiltrativas. Muy pequeños nódulos hipodensos tiroideos bilaterales. Área nodular mal definida mamaria izquierda de aproximadamente 31 mm.
Impresión: Leve derrame pleural bilateral. Atelectasia de lóbulos inferiores, según lo descrito. Vidrio esmerilado en el lóbulo superior derecho, que puede ser de origen inflamatorio. Dilatación e imagen hipodensa parietal de aorta ascendente, sugerente de un hematoma intramural. Moderado derrame pericárdico, con componente hemático. Extensa ateromatosis aórtica. Dilatación de la arteria pulmonar, sugerente de hipertensión pulmonar. Pequeñas adenopatías mediastínicas. Luxofractura y signos de sinovitis glenohumeral izquierda. Área nodular mamaria izquierda, que se sugiere estudiar en forma dirigida.